INFORME DE TC DE TÓRAX
DESCRIPCIÓN DE HALLAZGOS: Árbol traqueo-bronquial principal permeable. Pulmones hipoinsuflados, con condensación de ambos lóbulos inferiores, parte del segmento apico-posterior del lóbulo superior izquierdo y del segmento posterior del lóbulo superior derecho. En el segmento apical del lóbulo superior derecho y en el lóbulo medio se aprecian focos de relleno alveolar de hasta 20 mm. En el lóbulo medio se observan dos nódulos poligonales de 6 y 5 mm. Leve derrame pleural bilateral. Superficie del pericardio sin alteraciones. Corazón aumentado de tamaño. Calcificaciones coronarias. Grandes vasos mediastínicos de trayecto y calibre normales. Aorta ascendente levemente aumentada de calibre, mide 42 mm. Catéter venoso central derecho, con extremo distal en vena cava superior. Tubo endotraqueal a 37 mm de la carina. Sonda enteral con extremo inferior infradiafragmático. No se observan linfonodos mediastínicos aumentados de tamaño. Esqueleto torácico sin lesiones traumáticas ni infiltrativas evidentes. Signos de daño hepático crónico con hipertensión portal caracterizado por esplenomegalia y ascitis.
IMPRESIÓN: Condensaciones en ambos lóbulos inferiores y segmento ápico-posterior del lóbulo superior izquierdo y posterior del lóbulo superior derecho. Focos de relleno alveolar en segmento apical del lóbulo superior derecho y en el lóbulo medio, de probable naturales inflamatoria-infecciosa. Leve derrame pleural bilateral. Cardiomegalia. Leve dilatación de la aorta ascendente. Signos de daño hepático crónico con hipertensión portal caracterizado por esplenomegalia y ascitis.